INFORME DE TC DE TÓRAX
HALLAZGOS: Vía aérea principal permeable. No se observa imágenes de condensación. Atelectasias subsegmentarias en lóbulos inferiores. No se observa derrame pleural ni neumotórax. Grandes vasos mediastínicos de trayecto y calibre normales. Calcificaciones en plano valvular aórtico. Corazón de tamaño normal. Calcificaciones en arterias coronarias. Linfonodos mediastínicos e hiliares de tamaño normal.
IMPRESIÓN: Ateromatosis cálcica de arterias coronarias. Calcificaciones en plano valvular aórtico.